Hallazgos:
Vía aérea principal permeable. No se observa focos de condensación. Opacidad pulmonar plana en la periferia de la língula, posiblemente residual. Nódulo calcificado de 3 mm en segmento singular inferior, benigno. No se observa derrame pleural. Grandes vasos mediastínicos de calibre y trayecto conservados. Corazón de tamaño normal. Leve cantidad de líquido pericárdico. Linfonodos mediastínicos de tamaño normal. Pequeña hernia diafragmática posterior derecha con contenido adiposo. Imagen quística renal izquierda de aproximadamente 67 mm.

Impresión:
Leve derrame pericárdico.